TOMOGRAFÍA COMPUTADA DE TÓRAX

HALLAZGOS:
Árbol tráqueo bronquial principal permeable. Leve dilatación bronquial basal izquierda. En el segmento basal posterior del lóbulo inferior izquierdo se identifica un foco de condensación asociado a broncograma aéreo y rodeado de aumento atenuación en vidrio esmerilado. Se identifica además otra opacidad con atenuación en vidrio esmerilado en el segmento basal posterior de lóbulo inferior derecho con pequeños nódulillos. En el segmento lingular se identifican pequeños nódulos pulmonares centro-lobulillares algunos con morfología de “árbol en brote”. En el segmento apical del lóbulo superior derecho se identifica bandas lineales parcialmente retráctiles asociada a calcificaciones, de aspecto secuelar. Nódulo paracisural derecho de 4 mm., de forma triangular (imagen 135), con aspecto de linfonodo intrapulmonar. Superficie pleural y pericardio sin alteraciones. Corazón de tamaño normal. Grandes vasos mediastínicos de calibre y trayecto conservado. Ateromatosis calcificada en el arco aórtico. No se observan adenopatías hiliares o mediastínicas. Disminución difusa de la densidad ósea. No se observa lesiones traumáticas ni infiltrativas evidentes. Imagen nodular cortical renal derecha de 14 mm, hiperdensa, no caracterizable en este estudio no contrastado.

IMPRESIÓN:
Foco de condensación basal izquierdo sugerente de neumonía. Nódulo cortical renal derecho de carácter indeterminado. Ateromatosis calcificada aórtica.